TOMOGRAFÍA COMPUTADA DE TÓRAX
DESCRIPCIÓN DE HALLAZGOS: Traquea y bronquios principales permeables. Aumento del diámetro anteroposterior de la traquea como se observa en casos de enfermedad bronquial obstructiva crónica. Tubo traqueal bien situado. Moderado a severo enfisema centrolobulillar mayor en las regiones medias y superiores de ambos pulmones. En ambos lóbulos inferiores se observa condensación en segmento posterior asociado a tenue aumento de densidad en vidrio esmerilado y algunas opacidades nodulares centrolobulillares en vidrio esmerilado, hallazgos que pueden estar dado por fenómenos aspirativos. Tenue aumento de densidad en vidrio esmerilado en las regiones posteriores de lóbulos superiores adyacentes a la cisura. Superficies pleurales normales. Ateromatosis aórtica y de arterias coronarias. Corazón de tamaño normal. Sonda enteral. No se observan linfonodos hiliares o mediastínicos aumentados de tamaño. Catéter de Swan Ganz con extremo en arteria para el lóbulo inferior izquierdo.
IMPRESIÓN: Enfisema pulmonar. Condensación en segmentos posteriores de lóbulos inferiores que puede estar dado por fenómenos de aspiración. Ateromatosis aórtica y de arterias coronarias.